DESCRIPCIÓN DE HALLAZGOS: Tráquea y bronquios principales permeables. No se identifican focos de condensación. Los nódulos pulmonares en vidrio esmerilado en lóbulos superiores persisten de similar tamaño que en estudio previo (imágenes 51, 84 y 118). Los nódulos sólidos calcificados de 4 mm en segmentos basal lateral del lóbulo inferior derecho (imagen 214) y de 3 mm en el segmento anterior del lóbulo superior izquierdo (imagen 135) permanecen sin cambios. No han aparecido nuevos nódulos pulmonares. Superficies pleurales y pericardio sin alteraciones. Corazón de tamaño normal. Grandes vasos mediastínicos de calibre y trayecto normales. Tronco de la arteria pulmonar de 22 mm de diámetro. No se observa linfonodos mediastínicos aumentados de tamaño. Pequeñas imágenes hipodensas en cuerpos vertebrales, sin destrucción cortical, que han permanecido estables. No se identifican lesiones óseas de aspecto agresivo en el esqueleto torácico.
IMPRESIÓN: Nódulos pulmonares sub-sólidos y sólidos estables.